Tomografía computada de tórax
Descripción de hallazgos: Densidades lineales irregulares en el vértice de los lóbulos superiores, asociadas a bronquiectasias y bronquiectasia por tracción estables, posiblemente secuelares actínicas. Tenue opacidad vidrio esmerilado el segmento superior del lóbulo inferior izquierdo, estable, posiblemente en el mismo contexto. No se observa nódulos pulmonares sospechosos. Banda atelectásica en lóbulos inferiores, mayor a izquierda, donde se observa además varias densidades centrolobulillares mal definidas que no estaban presentes en estudio previo. Tráquea y bronquios principales permeables. No se observa derrame pleural. Corazón de tamaño normal. Pericardio fino. Calcificaciones coronarias. Grandes vasos mediastínicos permeables y de calibre normal, con algunas placas de ateroma parietales aórticas. No se observa adenopatías. No se identifica lesiones óseas destructivas.
Impresión: Cambios actínicos en lóbulos superiores. Densidades centrolobulillares en lóbulos inferiores sugerentes de proceso inflamatorio - infeccioso.